Informe de TC de tórax

Descripción de hallazgos:
Árbol traqueo-bronquial principal permeable. Engrosamiento de la pared bronquial de predominio derecho. No se observan imágenes de relleno alveolar, condensación ni nódulos mayores a 6 mm. Enfisema paraseptal en ambos campos pulmonares, asociado a patrón en mosaico. No se observa neumotórax, derrame pleural ni pericárdico. Corazón de tamaño normal. Grandes vasos mediastínicos de trayecto y calibre normales. Aorta con ateromatosis lineal en su cayado. No grado de linfonodos pretraqueales inferiores que en conjunto miden 14 x 20 mm. Esqueleto torácico sin lesiones traumáticas. Noveno arco costal izquierdo con secuela postraumática antigua.

Impresión:
Los cambios descritos en parénquima pulmonar son inespecíficos. No se puede descartar enfermedad pulmonar difusa. Pudiera ser de utilidad controlar resuelto cuadro actual. Fractura antigua costal izquierda en 9no arco. Enfisema paraseptal de moderada cuantía. Ateromatosis aórtica. Linfonodos mediastínicos de aspecto reactivo.